TC de tórax
Descripción de hallazgos: Árbol traqueo bronquial principal permeable. Vasos mediastínicos de trayecto y calibre conservado. Densidad nodular en mediastino anterior y lateral izquierdo, de aproximadamente 10 mm de diámetro. Pulmones adecuadamente insuflados, sin imágenes de nódulos. No se observan focos de condensación ni derrame pleural. No se observan linfonodos aumentados de tamaño. Corazón de tamaño normal.
Impresión: La densidad nodular del mediastino anterior puede corresponder a lesión dependiente del timo.